Descripción de hallazgos:
Árbol traqueo-bronquial principal permeable. Pulmones sin imágenes de condensación ni nódulos mayores de 4 mm. Imágenes de quísticas aéreas de 8-9 mm bilaterales, posiblemente quistes enfisematosos. Superficies pleurales y pericardio sin alteraciones. Corazón de tamaño algo aumentado, a expensas de las aurículas. Calcificaciones coronarias, del anillo mitral y en velos de la válvula aortica. Grandes vasos mediastínicos de trayecto y calibre normales. Calcificaciones en la pared de la aorta. No se observa linfonodos mediastínicos aumentados de tamaño. Esqueleto torácico sin lesiones traumáticas ni infiltrativas evidentes. Pequeño foco de enostosis en cabeza humeral derecha.

Impresión diagnóstica:
Ateromatosis calcificada coronaria y aortica.